TC de tórax
Hallazgos: Árbol traqueo-bronquial principal permeable. Escasas secreciones traqueales. Opacidades pleuroparenquimatosas en ambos ápices pulmonares, de aspecto residual y sin cambios. No se observa imágenes de condensación ni nódulos sospechosos. Nódulo sólido de 2 mm adyacente a la cisura menor derecha (imagen 135) con el aspecto de un linfonodo intrapulmonar. Superficies pleurales sin alteraciones. Discreto cantidad de líquido pericárdico. Corazón de tamaño normal. Grandes vasos mediastínicos permeables y de calibre normales. Escasas placas ateromatosas aórticas. No se observan adenopatías linfonodos mediastínicos ni axilares mayores de 10 mm. Pequeña adenopatía axilar izquierda algo redondeada, de 11 mm, sin variación significativa. Esqueleto torácico sin lesiones de aspecto agresivo evidentes. Hemangioma en el cuerpo vertebral T8.
Impresión: Examen sin evidencia de diseminación torácica de primario conocido. Pequeña adenopatía axilar izquierda, inespecífica, sin cambios. Mínimo derrame pericárdico. Leve ateromatosis aórtica.